Tomografía computada de tórax
Hallazgos: Se obtiene adecuado contraste de la arteria pulmonar y sus ramas. No se identifican defectos de llenado intraluminales. Tronco de la arteria pulmonar de calibre normal. Corazón de tamaño normal. Tubo endotraqueal bien posicionado. Árbol tráqueo-bronquial principal permeable. Grandes vasos mediastínicos de trayecto y calibre normal. Neumomediastino. Condensación de ambos lobulos inferiores. No es posible precisar si corresponden a fenómenos de atelectasia pasiva o focos neumónicos. Derrame pleural bilateral. No se observa linfonodos mediastínicos aumentados de tamaño. Líneas venosas con su extremo distal en vena cava superior. Cateter de Swan-Ganz con su extremo distal en tronco de arteria pulmonar.
Impresión: Examen negativo para tromboembolismo pulmonar.